TC DE TÓRAX

HALLAZGOS:
Árbol traqueo-bronquial principal permeable. Pulmones hiperinsuflados. No se observa focos de condensación. Nódulo sólido de 4 mm (imagen 229) en segmento basal lateral del LII. Nódulo cisural izquierdo de morfología trigonal, compatible con linfonodo. Superficies pleurales y pericárdicas sin alteraciones. Corazón de tamaño normal. Como variante anatómica se observa arco bovino. No se observan linfonodos mediastínicos. Esqueleto torácico con espondilosis multisegmentaria, sin lesiones traumáticas ni infiltrativas. Foco de enostosis en arco costal anterior de 6ta costilla derecha. Pequeña hernia hiatal por deslizamiento.

IMPRESIÓN:
Nódulo pulmonar izquierdo de naturaleza indeterminada. Pequeña hernia hiatal.